INFORME DE TC DE TÓRAX

HALLAZGOS:
Examen técnicamente adecuado, con buena opacificación de la arteria pulmonar y sus ramas. No se observan defectos de llene en el árbol arterial pulmonar compatibles con trombos. Tronco de la arteria pulmonar de 26 mm de diámetro. Cámaras cardiacas de tamaño conservado, con relación VD/VI < 1. Grandes vasos mediastínicos sin alteraciones. Como variante anatómica la arteria vertebral izquierda nace directamente del arco aórtico. No se observan linfonodos mediastínicos aumentados de tamaño. Superficies pleurales y pericardio sin alteraciones. Árbol traqueo-bronquial principal permeable. Compromiso parenquimatoso bilateral, caracterizado por áreas difusas de vidrio esmerilado de predominio periférico y basal, mayor a derecha, algunas de estas condensantes mayores hacia las bases. No se identifican nódulos sospechosos. Esqueleto torácico sin lesiones de aspecto agresivo. MPRESION TOMOGRAFICA: Examen sin evidencias de tromboembolismo pulmonar. Hallazgos altamente sugerentes de neumonía COVID 19.